TC de tórax

Hallazgos:
Examen técnicamente adecuado, con buena opacificación de la arteria pulmonar y sus ramas. No se observan defectos de llene en el árbol arterial pulmonar compatibles con trombos. Tronco de la arteria pulmonar de 23 mm de diámetro. Cámaras cardiacas de tamaño conservado, con relación VD/VI < 1. Grandes vasos mediastínicos sin alteraciones. Ateromatosis cálcica del arco aórtico y aorta descendente con escasas placas en vasos supraaórticos. No se observan linfonodos mediastínicos aumentados de tamaño. Superficies pleurales y pericardio sin alteraciones. Árbol traqueo-bronquial principal permeable. Ascenso del hemidiafragma derecho derecho. Enfisema paraseptal en los segmentos superiores y basales posteriores de ambos lóbulos inferiores. Cambios degenerativos de la columna vertebral. Fracturas desde la cuarta a séptima costillas derechas. Gran hernia abdominal en línea media supraumbilical, que contiene parte del estómago e intestino delgado y grueso, sin signos de complicación.

Impresión:
Examen sin evidencias de tromboembolismo pulmonar. Ateromatosis aórtica y de vasos supraaórticos. Enfisema paraseptal. Hernia abdominal sin signos de complicación. Fracturas costales derechas.